TC de tórax
Hallazgos: Examen técnicamente adecuado, con buena opacificación de la arteria pulmonar y sus ramas. No se observan defectos de llene en el árbol arterial pulmonar compatibles con trombos. Tronco de la arteria pulmonar de 21 mm de diámetro. Cámaras cardiacas de tamaño conservado, con relación VD/VI < 1. Grandes vasos mediastínicos sin alteraciones. No se observan linfonodos mediastínicos aumentados de tamaño. Superficies pleurales y pericardio sin alteraciones. Árbol traqueo-bronquial principal permeable. Pulmones levemente hipoinsuflados. Focos condensación bibasales, de aspecto atelectásico. Atelectasias subsegmentarias en ambos lóbulos superiores. Nódulo pulmonar de 3 mm en el segmento anterior del LSD, de aspecto indeterminado. Esqueleto torácico sin lesiones traumáticas ni infiltrativas evidentes.
Impresión: Examen sin evidencias de tromboembolismo pulmonar. Focos de atelectasia bibasales. Nódulo pulmonar en el segmento anterior del lóbulo superior derecho, de aspecto indeterminado.